Descripción de hallazgos:
Se logra adecuado contraste a nivel de arteria pulmonar y ramas segmentarias. No se observan defectos de llene sugerentes de trombos. Arteria pulmonar a nivel de la bifurcación de calibre normal, mide 26 mm a nivel del tronco pulmonar. Cámaras cardiacas de tamaño normal, sin desviación de septo y con relación VD/VI menor a 1. Árbol tráqueo-bronquial principal permeable. Bronquiectasias cilindricas bibasales. Grandes vasos mediastínicos de trayecto y calibre normal. Pulmones bien insuflados, sin imágenes de condensación. Bandas atelectásicas bibasales. Nódulo calcificado de 4 mm en el lóbulo medio. No se observa derrame pleural. No se observa linfonodos mediastínicos aumentados de tamaño. Hernia diafragmatica posterolateral derecha , conteniendo tejido adiposo, con anillo de 25 mm. Cambios degenerativos de la columna dorsal. Pequeños hemangiomas vertebrales.

Impresión:
Estudio sin evidencias de tromboembolismo pulmonar. Nódulo pulmonar calcificado en el lóbulo medio de naturaleza benigna. Hernia de Bochdaleck derecha. Atelectasias planas y bronquiectasias basales.